HALLAZGOS: Examen presenta artefacto de movimiento, en estas condiciones. Árbol traqueo-bronquial principal permeable. Pulmones poco insuflados, sin imágenes de condensación ni nódulos. Escaso enfisema centroacinar y paraseptal de predominio en lóbulos superiores. Superficies pleurales y pericardio sin alteraciones. Cardiomegalia a expensas de cámaras cardíacas izquierdas. Ateromatosis coronaria. Grandes vasos mediastínicos de trayecto y calibre normales. Ateromatosis aórtica y de vasos supraaórticos. No se observan linfonodos mediastínicos aumentados de tamaño. Esqueleto torácico sin lesiones de aspecto agresivo. Marcapasos en región pectoral izquierda con electrodos ubicados en aurícula y ventrículo derechos. Nódulo tiroideo derecho hipodenso de 16 mm. En los cortes visibles del abdomen se identifica disminución difusa de la densidad hepática y colecistolitiasis. Fractura por aplastamiento del cuerpo vertebral de L1.
IMPRESIÓN: Examen sin evidencia de neumonía. Enfisema pulmonar. Ateromatosis aortocoronaria y de vasos supraaórticos. Cardiomegalia. Nódulo tiroideo. Esteatosis hepática. Colecistolitiasis.